Tomografía computada de tórax

Hallazgos:
Tráquea y bronquios principales permeables. No se identifican imágenes de condensación. Numerosas opacidades nodulares, en su mayoría subpleurales o adosadas a las cisuras de entre 3 y 5 mm. La de mayor tamaño en relación a la cisura izquierda en segmento anteromedial del lóbulo inferior izquierdo (imagen 194). Banda parenquimatosa en el aspecto posterior del lóbulo inferior izquierdo, posiblemente cicatricial. Grandes vasos mediastínicos de calibre conservado. Placas ateromatosas hipodensas parcialmente calcificadas aórticas, siendo mayores en el arco y porción descendente, estas últimas de superficie irregular. Troncos vasculares supraaórticos de configuración habitual, con placas ateromatosas mixtas. Pericardio sin alteraciones. No se observa derrame pleural. Corazón de tamaño normal. Linfonodos mediastínicos y axilares menores de 10 mm. Esqueleto torácico sin lesiones agresivas evidentes. Nódulos tiroideos hipodensos bilaterales de hasta 9 mm.

Impresión:
Nódulos pulmonares de naturaleza indeterminada. Ateromatosis aórtica y de vasos supraaórticos. Nódulos tiroideos.